Hallazgos:
Árbol traqueo-bronquial principal permeable. Leve engrosamiento bronquial difuso. Pulmones con difusas opacidades en vidrio esmerilado, bilaterales y de predominio periférico, asociadas a engrosamiento reticular liso. No se identifican nódulos pulmonares mayores de 5 mm de diámetro. No se identifica derrame pleural, calcificaciones pleurales lineales bilaterales sin engrosamiento pleural ni nódulos evidentes. Pequeña calcificación gruesa en el pericardio de 9 mm de largo de lo largo, sin otras alteraciones evidentes. Corazón de tamaño normal. Grandes vasos mediastínicos de trayecto y calibre normales. Tronco arteria pulmonar de 24 mm de diámetro. Leve ateromatosis calcificada aórtica. Linfonodos paratraqueal inferior derecho de 10 mm de diámetro. Esqueleto torácico sin lesiones traumáticas ni destructivas evidentes.

Impresión:
Compromiso parenquimatoso pulmonar bilateral, multifocal y difuso altamente sugerente de neumopatía CoVID 19. Linfonodo paratraqueal inferior derecho. Leve ateromatosis calcificada aórtica. Calcificaciones pleurales bilaterales, inespecíficas pero que podrían estar en contexto de enfermedad pleuropulmonar asociada a asbesto.